TC de tórax
Hallazgos: Árbol traqueo-bronquial principal permeable. Severo derrame pleural derecho con atelectasia completa del LID y parcial de los lóbulos medio y superior derecho. Atelectasia subsegmentaria basal izquierda. Nódulos y masas pulmonares bilaterales, la mayor de 38 mm en la língula, de mayor tamaño que en examen previo. Pericardio sin alteraciones. Corazón aumentado de tamaño. Grandes vasos mediastínicos de trayecto normal. El tronco de la arteria pulmonar mide de 34 mm de diámetro. No se observan linfonodos mediastínicos aumentados de tamaño. Lesión focal en el cuerpo vertebral de T6 sugerente de hemangioma. Se observan múltiples imágenes nodulares en el hígado de aspecto neoplásico, ascitis y esplenomegalia de 14.7 cm de diámetro axial.
Impresión: Severo derrame pleural derecho asociado a atelectasia completa del LID y parcial del lóbulo medio y del superior derecho. Atelectasia subsegmentaria basal izquierda. Dilatación del tronco de la arteria pulmonar. Nódulos y masas pulmonares bilaterales de aspecto secundario. Múltiples lesiones focales hepáticas de aspecto neoplásico. Ascitis. Esplenomegalia. Lesión en el cuerpo vertebral de T6 sugerente de hemangioma.